Tomografía computada de tórax
Antecedentes clínicos: CA colorrectal. Se cuenta con tomografías previas, la última de 13 de mayo de 2015.
Descripción de hallazgos: Los nódulos pulmonares visualizados previamente han aumentado de tamaño p.ej. un nódulo del lóbulo inferior derecho que medía 9 mm, actualmente mide 20 mm (imagen 131). Esta lesión presenta signos de invasión del bronquio segmentario posterior. Otro nódulo del lóbulo inferior izquierdo que medía 7 mm, mide 12 mm (imagen 115). Además en la base del lóbulo inferior derecho se observa una lesión periférica, aspecto nodular, de 20 mm , mal delimitada, de base pleural, que puede corresponder a una lesión secundaria o bien un foco inflamatorio - hemorragia. No se observa derrame pleural. Corazón y grandes vasos sin cambios. No observo trombos en la circulación pulmonar. Adenopatía subcarinal de 14 mm (previamente medía 4 mm). No se observan lesiones óseas.
Impresión diagnóstica: Significativa aumento de tamaño nódulos pulmonares. Adenopatía mediastínica.